TOMOGRAFÍA COMPUTADA DE TÓRAX

HALLAZGOS:
La vía aérea central de permeable. En el parénquima pulmonar muestra volumen y arquitectura normales, sin áreas de condensación. Nódulo de 2 mm en lóbulo medio (imagen 160) sin cambios. No se observan nódulos pulmonares nuevos. Pleura, pericardio sin alteraciones. Corazón y estructuras vasculares mediastínicas de calibre y configuración normales, no hay adenopatías hiliares ni mediastínicas. No se demostró lesión ósea destructiva.

IMPRESIÓN DIAGNÓSTICA:
Sin evidencia de diseminación torácica, pequeño nódulo pulmonar estable.